TC de tórax

Descripción de hallazgos:
Se observa un conglomerado de adenopatías ocupando al menos la cadena cervical lateral baja y región supraclavicular a izquierda. No se observan adenopatías mediastínicas. Árbol traqueal y bronquios principales permeables. Grandes vasos mediastínicos sin alteraciones. Parénquima pulmonar sin evidencias de nódulos. Corazón de tamaño normal.

Impresión:
Conglomerado de adenopatías cervicales, se sugiere complementar con TAC de cuello.